Tomografía computada de tórax
Hallazgos: Defecto de llene parcial central en rama arterial para el segmento posterior del LID, de aspecto agudo. Bronquiectasias cilíndricas en el lóbulo superior izquierdo y signos de bronquiolitis constrictiva asociados. Enfisema paraseptal de predominio en lóbulos superiores, sin cambios. Gruesas opacidades de contorno irregular apicales en LSI de aspecto cicatricial, con retracción de la pleura. Opacidades reticulares pulmonares periféricas bilaterales, de predominio basal, asociadas a escasos elementos de fibrosis (sin panal) , sin cambios. Nódulo sólido de 6 mm (179) en segmento superior de LID sin cambios significativos. Grandes vasos mediastínicos permeables y de calibre normal. Calcificaciones parietales aórticas. Se mantiene estenosis de la arteria subclavia izquierda en 50% aproximadamente. Corazón con dilatación del VI, que presenta adelgazamiento de la pared lateral. Se mantiene área lineal hipodensa subendocárdica. No se observa derrame pericárdico. Pequeñas calcificaciones coronarias. Tiroides aumentada de tamaño, con nódulos hipodensos bilaterales, sin cambios. No se observan adenopatías mediastínicas, hiliares ni axilares mayores a 10 mm. Leve dilatación del esófago
Impresión: Tromboembolia pulmonar agudo de rama segmentaria posterior en LID, sin evidencias de sobrecarga derecha. Nódulo sólido indeterminado. Enfisema y signos de enfermedad pulmonar difusa con algunos elementos de fibrosis patrón posible UIP., estable Bronquiectasias y signos de enfermedad de la vía aérea pequeña en LSI.